TC DE TÓRAX

HALLAZGOS:
Nódulo de 1 cm de diámetro en el segmento antero medial del lóbulo inferior izquierdo. Árbol traqueo bronquial principal permeable. No se observan linfonodos mediastínicos aumentados de tamaño. Estructuras vasculares mediastínicas sin alteraciones, solo algunas placas calcificadas en las paredes aórticas.

IMPRESIÓN:
Nódulo de naturaleza indeterminada en el lóbulo inferior izquierdo.